Informe de TC de tórax
Antecedentes clínicos: Sospecha cáncer de recto.
Hallazgos: Árbol traqueobronquial principal permeable. Pulmones adecuadamente insuflados, sin imágenes de condensación ni nódulos. Atelectasia lineal en lóbulo medio. Superficies pleurales y pericardio sin alteraciones. Corazón de tamaño normal. Grandes vasos mediastinicos de trayecto y calibre conservados. Carótida izquierda emerge desde tronco braquiocefálico. No se observa linfonodos mediastinicos aumentados de tamaño. Esqueleto sin lesiones traumáticas ni infiltrativas evidentes.
Impresión: Examen sin hallazgos patológicos.